HALLAZGOS:
Árbol traqueobronquial principal permeable. No se identifican imágenes de condensación ni nódulos sospechosos mayores de 3 mm. Pequeño nódulo calcificado apical derecho de 2 mm benigno y opacidad nodular de morfología poligonal en segmento anterior del lóbulo superior derecho (imagen 118), que puede corresponder a un linfonodo intrapulmonar. Pericardio y superficies pleurales sin alteraciones. Leve dilatación de la aorta ascendente, con calibre máximo de 41 mm. Tenues calcificaciones parietales en arco aórtico. Restantes grandes vasos mediastínicos de calibre y trayecto conservados. Corazón de tamaño normal. No se identifican adenopatías mediastínicas ni axilares. Esqueleto torácico sin lesiones agresivas evidentes. Cambios degenerativos en columna dorsal.

IMPRESIÓN:
Examen sin evidencia de diseminación intratorácica de primario en estudio. Leve dilatación y ateromatosis aórtica.